TC DE TÓRAX
DESCRIPCIÓN DE HALLAZGOS: Vía aérea principal permeable. No se observa imágenes de condensación. Nódulo sólido de 13 mm en el segmento apicoposterior del lóbulo superior izquierdo, sin cambios. Enfisema centrolobulillar en lóbulos superiores. No se observa derrame pleural ni neumotórax. Masa sólida mediastínica superior izquierda de 32 x 23 mm, que engloba la arteria subclavia izquierda y ramas adyacentes, las que se encuentran permeables, sin cambios significativos respecto a examen previo. Grandes vasos mediastínicos de trayecto conservado, con algunas placas de ateroma calcificadas parietales aórticas y de troncos supraaórticos. El tronco de la arteria pulmonar mide 31 mm. Corazón de tamaño normal. Calcificaciones en arterias coronarias. Linfonodos mediastínicos y retrocrurales sin cambios significativos. Nódulo calcificado mamario izquierdo de 7 mm, sin cambios. Catéter venoso yugular derecho con extremo insinuado en aurícula derecha.
IMPRESIÓN: Nódulo sólido pulmonar izquierdo sin variaciones de tamaño. Masa mediastínica izquierda y adenopatías mediastínicas estables en tamaño. Enfisema pulmonar. Leve aumento de calibre de la arteria pulmonar. Ateromatosis cálcica de aorta, tronco supraaórticos y arterias coronarias.